Hallazgos:
Árbol traqueobronquial principal permeable. No se observa imágenes de condensación ni nódulos sospechosos. Superficies pleurales y pericardio sin alteraciones. Corazón de tamaño normal. Grandes vasos mediastínicos de trayecto y calibre normales. La adenopatía prevascular y las adenopatías de las cadenas mamarias no presentan cambios significativos de morfología y tamaño, miden hasta 10 mm. No se identifica adenopatías axilares. Esqueleto torácico sin lesiones traumáticas ni infiltrativas evidentes. Implantes mamarios bilaterales,

Impresión:
Adenopatías de las cadenas mamarias y prevascular sin cambios.